TC de tórax
Hallazgos: Traquea y bronquios principales permeables. Pulmones insuflados, no observo imagen de consolidación o nódulos. Mediastino libre, sin adenopatías. Corazón y grandes vasos de calibre y trayecto normales.
Impresión diagnóstica: Sin evidencia de diseminación torácica.